Hallazgos:
Arbol traqueo-bronquial principal permeable. Se observa persistencia de las opacidades en vidrio esmerilado de forma difusa en comparación con el examen previo, y de las condensaciones perihiliares derechas. No hay variación de los focos de fibrosis ni su patrón de distribución. Persisten lobulillos hiperlucidos que pudieran corresponder a atrapamiento aéreo, principalmente en el segmento medial del lóbulo inferior derecho. Se observan bulas del segmento basal anterior del lóbulo inferior derecho y del segmento posterior del lóbulo inferior izquierdo de similar cuantía que el examen previo. No se observa derrame pleural. Pericardio sin alteraciones. Retracción pleural en relación a elementos de sutura en el hemitórax derecho, de aspecto post quirúrgico. Corazón aumentado de tamaño, sin cambios respecto al examen previo. Tronco de la arteria pulmonar mide 40 mm. Aorta de calibre conservado con calcificaciones marginales de la pared. Resto de los grandes vasos mediastínicos sin alteraciones. Adenopatías paratraqueales derechas inferiores sin cambios. Adenopatía subcarinal de 1 cm sin cambios.

Impresión:
Control de enfermedad pulmonar difusa fibrosa que de acuerdo a antecedentes corresponde a neumonitis por hipersensiblidad que no muestra variación morfologica significativa en comparación con el examen previo. Signos de hipertension pulmonar.